Tomografía computada de tórax
Hallazgos: Artefacto de movimiento respiratorio que limita el estudio. Han aparecido focos de condensación en los segmentos apical y posterior del lóbulo superior derecho, lateral del lóbulo medio y en los segmentos superior, basal lateral y basal posterior del lóbulo inferior derecho. También se observan pequeños focos parcheados de vidrio esmerilado del segmento superior del lóbulo inferior izquierdo. Leve derrame pleural bilateral, mayor a izquierda. Atelectasia parcial del lóbulo inferior izquierdo. No se observa nódulos sospechosos. Hernia hiatal con ascenso del fondo del cuerpo gástrico al tórax, sin cambios significativos. No han aparecido adenopatías mediastínicas. Corazón de tamaño normal. Pericardio fino. Grandes vasos mediastínicos de trayecto y calibre normales. Pequeñas placas ateroma cálcicas en arco aórtico. Múltiples fracturas costales bilaterales, algunas con consolidación parcial, sin cambios. Vesícula en porcelana y colelitiasis.
Impresión diagnóstica: Neumonía multilobar asociada a leve derrame pleural bilateral, mayor que en estudio previo. Ateromatosis aórtica. Resto sin cambios.